Informe de TC de tórax

Hallazgos:
Examen limitado por artefacto de movimiento respiratorio. Adecuada opacificación de la arteria pulmonar y sus ramas principales. Pequeño defecto de llene central en rama para el segmento basal lateral del lóbulo inferior izquierdo, compatible con trombo. Tronco de la arteria pulmonar de 27 mm de diámetro. Cámaras cardiacas de tamaño conservado, con relación VD/VI < 1. Aorta torácica de calibre normal. Linfonodos mediastínicos menores de 10 mm. Árbol traqueo-bronquial principal permeable. Foco de condensación y atelectasia de gran parte del LII. Fenómenos atelectásicos basales derechos. Derrame pleural izquierdo con densidad líquida, de leve cuantía. No se evidencia neumotórax. Catéter yugular interno derecho con extremo en tronco venos braquiocefálico derecho. Enfisema de partes blandas cervical y toracoabdominal a izquierda y dorsal superior. Aumento de la densidad de las partes blandas del hipocondrio izquierdo, sin colecciones líquidas. Artrodesis de columna dorsolumbar. Imágenes focales hipodensas periféricas en el bazo de hasta 16 mm, de naturaleza indeterminada.

Impresión:
Tromboembolismo pulmonar segmentario izquierdo sin signos de sobrecarga ventricular. Foco de condensación y atelectasia en LII. Derrame pleural izquierdo leve.